TC de tórax

Descripción de hallazgos:
Se observa defecto de llene a nivel de la rama subsegmentaria del segmento basal posterior derecho y defecto parciales en ramas segmentarias basales bilaterales. Tronco de la arteria pulmonar mide 2,6 cm. Cámaras cardiacas de tamaño normal, sin desviación de septo y con relación VD/VI menor a 1. Árbol tráqueo-bronquial principal permeable. Aterosclerosis aórtica. Pulmones sin focos de condensación. Bandas atelectásicas subsegmentarias basales bilaterales por hipoventilación. Nódulo de 5 mm de diámetro ubicado en segmento lateral del lóbulo medio. Nódulo de 5 mm ubicado en segmento apical el LSD. Nódulo de 1 cm ubicado en el segmento lateral del LII, con calcificación en su interior. Superficies pleurales normales. Linfonodos mediastínicos normales. Nódulo tiroideo istmico de 26 mm de diámetro. Ateromatosis aórtica.

Impresión:
Tromboembolismo pulmonar de ramas segmentarias basales y subsegmentaria derecha sin signos de sobrecarga ventricular. Nódulos pulmonares de naturaleza indeterminada. Nódulo tiroídeo como hallazgo incidental..